HALLAZGOS: Tráquea y bronquios permeables, de calibre conservado. Enfisema pulmonar sin cambios. Nódulos pulmonares bilaterales, de 5 mm. o menos, sin cambios al comparar con estudios previos. Superficies pleurales normales, sin derrame. Silueta cardíaca de tamaño normal. Arteriosclerosis aórtica. Linfonodos hiliares y mediastínicos sin cambios.
IMPRESIÓN DIAGNÓSTICA: Control de nódulos pulmonares sin variación al comparar con estudios anteriores. Enfisema pulmonar.